Descripción de hallazgos: Árbol traqueobronquial principal permeable. Pulmones poco insuflados. Opacidades difusas, de predominio en vidrio esmerilado, y con pequeñas zonas de consolidación especialmente en el campo pulmonar derecho, asociado a engrosamiento de los septos interlobulillares y del intersticio axial peribroncovascular. Derrame pleural bilateral de leve cuantía, sin evidencia de encapsulamiento. Crecimiento de aurícula izquierda, calcificación severa de los vasos coronarios. Mínima calcificación de la válvula aórtica, moderada calcificación de la aorta torácica. No hay derrame pericárdico. No observo adenopatías mediastínicas, ganglios visibles en la región paratraqueal y subcarinal con diámetro menor a 10 mm. Cambios degenerativos de la columna dorsal.
Impresión diagnóstica: Opacidades pulmonares difusas consistentes con edema pulmonar. Leve derrame pleural bilateral asociado. Dilatación de aurícula izquierda, ateromatosis aortocoronaria.